TC de tórax

Descripción de hallazgos:
Árbol traqueobronquial principal permeable. Pulmones adecuadamente insuflados, sin imágenes de condensación. Se observan varios nódulos pulmonares: - Apical del lóbulo superior derecho y lóbulo medio opacidad nodular de 4 y 9 mm respectivamente. - Basal anterior del LID un nódulo bien definido de 6 mm. - Basal anterior del lóbulo inferior derecho un nódulo de 5 mm, adyacente a la superficie del diafragma. - Basal lateral del lóbulo inferior derecho nódulo sólido de 3 mm. - Basal antero-medial y superior del inferior izquierdo opacidades en vidrio esmerilado de 3 mm y otro apical izquierdo de igual diámetro. Pequeña opacidad en vidrio esmerilado en el segmento apical izquierdo de 12 mm. Superficies pleurales y pericardio sin alteraciones. Corazón de tamaño normal. Grandes vasos mediastínicos de trayecto y calibre normal. El tronco de la arteria pulmonar mide 22 mm., la aorta ascendente 28 mm y la aorta descendente 21 mm. No se observa linfonodos mediastínicos aumentados de tamaño. Esqueleto torácico sin lesiones patológicas significativas.

Impresión:
Pequeños nódulos pulmonares bilaterales, de naturaleza indeterminada. Se sugiere control en 6 meses en caso de no existir factores de riesgo.